Antecedentes clínicos: Tumor de uréter izquierdo.
Hallazgos: Vía aérea principal permeable. No se observa focos de condensación pulmonar. Pequeños nódulos calcificados pulmonares bilaterales, benignos. No se observa nódulos sospechosos. Superficies pleurales y pericardio finas, sin derrame. Se visualiza cisura accesoria en la língula. Grandes vasos mediastínicos de calibre y trayecto normales. Tronco de la arteria pulmonar de 25 mm de diámetro. Ateromatosis calcificada aorto-coronaria. No se observan linfonodos mediastínicos mayores de 10 mm de diámetro, algunos hiliares derechos calcificados. Espondilosis dorsal. En el esqueleto torácico no se visualizan lesiones óseas traumáticas ni destructivas. En la porción visible del abdomen se visualiza al menos dos cálculos calcificados en vesícula biliar. Pequeñas calcificaciones hepáticas redondeadas sugerentes de granulomas. Pequeña burbuja de gas en la pelvis renal izquierda.
Impresión: Examen sin evidencia de diseminación torácica de neoplasia primaria. Ateromatosis aorto-coronaria. Colecistolitiasis.